TOMOGRAFÍA COMPUTADA DE TÓRAX
HALLAZGOS: Artefactos por movimientos respiratorios. Árbol traqueo-bronquial principal permeable. Atelectasias completa de LID con broncograma mucoso, atelectasia pasiva parcial de LII. Se observa bronquiectasias cilíndricas en LII Atelectasia subsegmentaria en segmento posterior de LSD. Opacidad en vidrio esmerilado en segmento anterior de LSD. Nódulo sólido en LM (imagen 141) de 5 mm. Derrame pleural leve bilateral. Pericardio sin alteraciones. Corazón de tamaño normal. Ateromatosis cálcica aórtica en porciones de arco aórtico, torácica y abdominal. Calcificación parietal en origen de arteria subclavia izquierda. Grandes vasos mediastínicos de trayecto y calibre normales. Se observa adenopatía supradiafragmática derecha (10 mm. de diámetro). Tiroides de tamaño aumentado, nodular, especialmente su lóbulo derecho, asociado a calcificaciones, de ubicación parcialmente intratorácica. Columna dorsal con leves cambios degenerativos. Esqueleto torácico sin lesiones.
IMPRESIÓN: Nódulo pulmonar, de aspecto indeterminado. Atelectasia casi completa LID y subsegmentaria en lóbulo superior derecho y LII. Derrame pleural leve bilateral. Linfoadenopatía supradiafragmática derecha. Ateromatosis cálcica aórtica. Bocio nodular, parcialmente torácico.